Tomografía computada de tórax

Descripción de hallazgos:
Árbol traqueo-bronquial principal permeable. Persisten tenues opacidades multifocales peribronquiales en vidrio esmerilado en ambos lobulos inferiores, sin variación respecto a examen previo. No han aparecido nuevas opacidades parenquimatosas. Leve dilatacion de aorta descendente (36 mm ) . Resto de grandes vasos mediastinicos de calibre normal. No se observan linfonodos aumentados de tamaño. Corazón de tamaño normal. Superficies pleurales y pericardica sin alteraciones. No se observa derrame pleural. Esqueleto torácico sin alteraciones.

Impresión diagnóstica:
Persistencia de neumonia multifocal que impresionan en regresión respecto a examen previo. Leve ectasia de aorta descendente.